Informe de TC de tórax
Descripción de hallazgos: Árbol traqueobronquial principal permeable. Secreciones en bronquios segmentarios basales derechos. Enfisema centrolobulillar y paraseptal leve. Opacidades en vidrio esmerilado y leve condensación peribronquial, nódulos centrolobulillares, algunos con morfología de árbol en brote árbol en brote en segmento basal posterior del LID. Fino retículo periférico inespecífico. Algunos nódulos pequeños calcificados de aspecto benigno. Nódulo sólido de 2 mm, en el segmento apicoposterior del LSI, impresiona impactación mucosa (Imagen 64). Nódulo sólido de 3 mm, en el segmento anterior del LSI, impresiona linfonodo típico (Imagen 82). No se aprecia derrame pleural. Corazón de tamaño normal. Pericardio sin alteraciones. Calcificaciones de arterias coronarias. Grandes vasos mediastínicos de trayecto y calibre normales. Algunas calcificaciones parietales de la aorta. No se observa linfonodos mediastínicos aumentados de tamaño. No se aprecia lesiones óseas traumáticas ni destructivas.
Impresión diagnóstica: Estudio sin evidencias de diseminación torácica de primario conocido. Nódulos centrolobulillares y árbol en brote basal derecho compatible con un compromiso inflamatorio-infeccioso. Leve ateromatosis aortocoronaria.